TC de tórax
Descripción de hallazgos: Árbol traqueo bronquial principal permeable. Disminución de volumen del pulmón derecho, con ascenso del hemidiafragma ipsilateral. Opacidades reticulares periféricas y peribroncovasculares, asociadas con bronquiectasias y bronquiolectasias por tracción y vidrio esmerilado, sin evidencias de panalización, que impresiona con discreto aumento, especialmente en los lóbulos inferiores. Disminución de tamaño de los nódulos pulmonares mencionados en el examen previo, en particular el nódulo en el segmento ápico-posterior del lóbulo superior izquierdo que antes media 7.3 mm, actualmente mide 4 mm. Corazón de tamaño normal. No se observa derrame pleural. Tronco de la arteria pulmonar aumentado de calibre, mide 31 mm. Placas calcificadas aórticas y coronarias. Linfonodos paratraqueales derechos inferiores de hasta 11 mm. Esqueleto torácico sin evidencias de lesión ósea destructiva. Nódulo tiroideo derecho hipodenso sin cambios.
Impresión: Enfermedad pulmonar intersticial difusa fibrótica, con discreta progresión respecto a TC previa. Nódulos pulmonares de menor tamaño respecto a examen previo. Ateromatosis calcificada aortocoronaria.